Descripción de hallazgos:
Árbol traqueobronquial principal permeable. No se observa focos de condensación ni nódulos pulmonares. Pequeña cisura accesoria en la língula. Pericardio y superficies pleurales normales. Corazón de tamaño normal. Grandes vasos mediastínicos de trayecto y aspecto normal. Tronco de la arteria pulmonar mide 27 mm. Linfonodos mediastínicos, hiliares y axilares menores de 10 mm. Pared torácica sin lesiones traumáticas ni infiltrativas. Engrosamiento mucoso de los senos maxilares, de aspecto inflamatorio.

Impresión:
Sin signos de diseminación torácica.